TOMOGRAFÍA COMPUTADA DE TÓRAX
DESCRIPCIÓN DE HALLAZGOS: Árbol traqueo-bronquial principal permeable. Pulmones sin imágenes de condensación. Múltiples nódulos pulmonares subsolidos bilaterales estables, sin cambios con respecto al control previo. Nódulo sólido de 3 mm del LM sin cambios (imagen 185). No han aparecido nuevos nódulos. Superficies pleurales y pericardio sin alteraciones. Corazón de tamaño normal. Grandes vasos mediastínicos de trayecto y calibre normales. Arteria subclavia derecha aberrante como variante anatómica. No se observan linfonodos mediastínicos aumentados de tamaño. Pequeñas imágenes óseas líticas de contornos bien delimitados, más evidentes en cuerpos vertebrales que no han variado en los controles.
IMPRESIÓN: Nódulos pulmonares bilaterales sin cambios. Pequeñas lesiones óseas líticas sin cambios. Se sugieren evaluar dirigidamente si clínicamente se justifica.